TC de tórax

Hallazgos:
Se obtiene contraste adecuado de la arteria pulmonar y sus ramas. El tronco de la arteria pulmonar se observan de calibre dentro de rangos normales. No se observa defecto de llene sugerente de trombo. Extenso derrame pleural izquierdo loculado con condensación y atelectasia global del pulmón izquierdo. La superficie pleural izquierda presenta algunas imágenes de engrosamiento nodular compatible con metástasis. En el pulmón derecho se identifican numerosos nódulos compatibles con metástasis. Drenaje pleural derecho en el plano de la cisura mayor. El árbol principal permeable. El bronquio del lóbulo inferior derecho está parcialmente colapsado por la atelectasia pasiva. Adenopatías hiliares y mediastínicas bilaterales. Cámaras cardíacas de tamaño normal. Derrame pleural derecho laminar. Neumotórax derecho laminar. Tubo endotraqueal en posición adecuada. Numerosas lesiones líticas y blásticas en esqueleto visible. Fractura costal en hueso patológico a izquierda.

Impresión diagnóstica:
Enfermedad metastásica pulmonar, pleural y osea. Derrame pleural masivo loculado a izquierda. Neumotorax laminar derecho.